Tomografía computada de tórax

Hallazgos:
Artefactos de movimiento. Se logra contraste suficiente a nivel de arteria pulmonar y ramas segmentarias. No se observan defectos de llene sugerentes de trombos. Arteria pulmonar a nivel de la bifurcación de calibre normal, mide 26 mm. Cámaras cardiacas de tamaño normal, sin desviación de septo y con relación VD/VI menor a 1. Árbol tráqueo-bronquial principal permeable. Leve engrosamiento bronquial. Grandes vasos mediastínicos de trayecto y calibre normal. Pulmones sin imágenes de condensación. Nódulo sólido de 5 mm en el segmento anterior del LSI y dos nódulos de 4 mm en el segmento lateral del lóbulo medio. Enfisema paraseptal y centrolobulillar. Opacidades lineales periféricas en banda basales bilaterales y en segmento lingular de aspecto atelectásico. No se observa derrame pleural. No se observa linfonodos mediastinicos aumentados de tamaño. Adenopatía hiliar izquierda de 10 mm En imágenes de abdomen superior se observa hígado de contornos levemente nodulares con prominencia del lóbulo caudado y leve esplenomegalia (mide 12 cm de diámetro mayor).

Impresión:
Examen negativo para tromboembolismo pulmonar. Adenopatía hiliar izquierda. Enfisema pulmonar. Nódulos pulmonares bilaterales de naturaleza indeterminada. Signos de daño hepático crónico.